TC de tórax
Hallazgos: Árbol traqueo-bronquial principal permeable. Leve engrosamiento bronquial. No se observa foco de condensación. Opacidades en banda peribroncovasculares bilaterales bibasales retráctiles, de aspecto cicatricial. Pequeños nódulos centrolobulillares periféricos en los lóbulos superiores, con aspecto de bronquiolitis respiratoria, sin cambios. No han aparecido nódulos mayores a 5 mm. Enfisema pulmonar paraseptal leve. Superficie pleural y pericárdica sin alteraciones. Corazón de tamaño normal. Calcificaciones coronarias. Signos de trombosis crónica de venas yugular externa y braquiocefálica izquierdas. Restantes vasos mediastìnicos de trayecto y calibre normales, el tronco de la arteria pulmonar mide 20 mm. Ateromatosis aórtica. No se observa linfonodos mediastínicos aumentados de tamaño. Estomago ascendido al hemitórax derecho posterior, con anastomosis esófago-gástrica amplia, sin nódulos adyacentes. Esqueleto óseo torácico sin lesiones de aspecto traumático ni infiltrativo. Osificación del ligamento longitudinal anterior vertebral.
Impresión diagnóstica: Sin evidencia de diseminación secundaria. Enfisema pulmonar leve. Trombosis crónica venosa yugular y braquiocefálica izquierdas. Ateromatosis aortocoronaria.